INFORME DE TC DE TÓRAX

HALLAZGOS:
Examen técnicamente adecuado, con buena opacificación de la arteria pulmonar y sus ramas. No se observan defectos de llene en el árbol arterial pulmonar compatibles con trombos. Tronco de la arteria pulmonar de 23 mm de diámetro. Cámaras cardiacas de tamaño conservado, con relación VD/VI < 1. Grandes vasos mediastínicos sin alteraciones. No se observan linfonodos mediastínicos aumentados de tamaño. Superficies pleurales y pericardio sin alteraciones. Árbol traqueo-bronquial principal permeable. Nódulo de 5 mm en el segmento superior del lóbulo inferior derecho (imagen 139). Esqueleto torácico sin lesiones traumáticas ni infiltrativas evidentes. En imágenes de abdomen superior se observan dos cálculos de hasta 3 mm en el riñón derecho, no obstructivos.

IMPRESIÓN:
Examen sin evidencias de tromboembolismo pulmonar. Nódulo pulmonar derecho de naturaleza indeterminada. Nefrolitiasis derecha.